Tomografía computada de tórax
Antecedentes clínicos de agotamiento de acceso vasculares. Fístula arteriovenosa protésica en extremidades superiores e inferiores y prótesis cervical. Hallazgos. Injerto vascular permeable en región anterior del tórax que conecta arteria subclavia derecha y vena yugular izquierda. Se observa defecto lineal sub oclusivo de 7 mm en la anastomosis con la vena yugular interna izquierda. Hay algunas burbujas de gas y edema del tejido subcutáneo regional, sin colecciones delimitadas. No hay representación de la vena subclavia derecha, ni del tronco venoso braquiocefálico, y colaterales venosas regionales en la región superior del brazo, pared torácica superior y cervical baja derechas. La vena cava superior se presenta permeable, con moderada estenosis previo a la unión con atrio derecho. Vena cava inferior permeable en el segmento visible. Tráquea y bronquios de calibre normal. Atelectasia parcial en lóbulo inferior izquierdo. No se identifican áreas de condensación ni lesiones nodulares pulmonares. Granuloma calcificado de 2 mm lóbulo inferior derecho. Cavidad pleurales libres. Corazón sin dilatación evidente de sus cavidades. Arteria pulmonar de calibre conservado. Aorta de calibre y trayecto normales. Vena cava superior permeables. Mide 14 mm. Troncos vasculares supraaórticos de calibres normales, permeables. No se identifican adenopatías mediastínicas ni axilares. Osteopenia difusa. Esclerosis en arcos costales derechos sin rasgos de fractura evidentes.
Impresión diagnóstica: Injerto vascular en tórax anterior asociado a cambios inflamatorios difusos y algunas burbujas de gas en tejido subcutáneo adyacente, trombosis suboclusiva a nivel de anastomosis yugular izquierda. Trombosis crónica no recanalizada de venas subclavia derecha y braquiocefálica derecha. Moderada circulación venosa colateral.